TC de tórax
Hallazgos: La tráquea y los bronquios principales permeables. No observo bronquiectasias. Dos pequeños nódulos de menos de 4 mm. subpleurales en el lóbulo superior derecho. Una atelectasia subsegmentaria en el segmento posterior del lóbulo superior derecho. No observo derrame pleural ni neumotórax. Corazón de tamaño normal, calcificaciones finas en la aorta ascendente y descendente y en arco de arteria pulmonar de calibre normal. No hay derrame pleural ni pericárdico. Los cortes del abdomen superior muestran aparente hidronefrosis izquierda v/s quiste parapiélico.
Impresión: Pequeños nódulos pulmonares sugerentes de linfonodos intra-pulmonares. Ateromatosis aorto coronaria. Quiste parapiélico izquierdo v/s hidronefrosis, se sugiere estudio dirigido.